Tomografía computada de tórax
Hallazgos: Tráquea y bronquios principales permeables. En el parénquima pulmonar no se observan nódulos ni signos de compromiso intersticial. Superficiales pleurales normales. Corazón y grandes vasos de tamaño normal. No se observan linfonodos mediastínicos aumentados de tamaño.
Impresión: Examen sin hallazgos sugerentes de diseminación secundaria intratorácica.